Informe de TC de tórax

Hallazgos:
Árbol tráqueo bronquial principal permeable. En segmento posterior del lóbulo superior derecho, en situación subpleural, se observa pequeño nódulo de 3 mm (imagen 115). No se observa otros nódulos mayores a 3 mm. No se observa foco de condensación. Superficies pleurales y pericardio sin alteraciones. Corazón de tamaño normal. Grandes vasos mediastínicos de calibre y trayecto normales. No se observa linfonodos mediastínicos aumentados de tamaño. Ausencia del lóbulo tiroideo derecho. Esqueleto torácico sin lesiones líticas ni infiltrativas evidentes. Pequeños nódulos hipodensos en el lóbulo hepático izquierdo, de 5 mm, de aspecto quístico.

Impresión:
Examen sin evidencias de compromiso secundario.